INFORME DE TC DE TÓRAX
HALLAZGOS: Árbol traqueo-bronquial principal permeable. Leves dilataciones bronquiales cilíndricas en segmentos basales de lóbulos inferiores mayor a izquierda y densidades lineales bilaterales de aspecto atelectásico en segmentos basales de los lóbulos inferiores. Algunas imágenes de impactación mucosa bronquial. No se observan focos de condensación . Nódulo de 4 mm en segmento inferior de la língula (imagen 199). Superficies pleurales y pericardio sin alteraciones. Corazón de tamaño normal. Grandes vasos mediastínicos de trayecto y calibre normales. No se observa adenopatías mediastínicas. Esqueleto torácico sin lesiones traumáticas ni destructivas.
IMPRESIÓN: Leves dilataciones bronquiectásicas en lóbulos inferiores asociado a atelectasias lineales en segmentos basales de lóbulos inferiores, de aspecto residual. Pequeño nódulo pulmonar de aspecto indeterminado.